Informe de TC de tórax

Hallazgos:
Arbol tráqueo bronquial principal permeable. El calibre y morfología de la traquea es normal. No se identifica engrosamiento de la pared traqueal o zonas de estenosis. Bronquios principales sin alteraciones. No se observan focos de condensación ni nódulos. Pleura y pericardio sin alteraciones. Grandes vasos mediastínicos de trayecto y calibre conservado. El tronco de la arteria pulmonar mide 22 mm., la raíz de la aorta mide 32 mm. No se observan linfonodos mayores a 10 mm. No se identifican lesiones óseas destructivas en estas proyecciones.

Impresión:
Examen sin hallazgos significativos.